Tomografía computada de tórax
Hallazgos: Arbol tráqueo bronquial principal permeable. Pulmones adecuadamente insuflados. No se observan imágenes de condensación ni nódulos sospechosos. Superficies pleurales y pericardio sin alteraciones. Grandes vasos mediastínicos de trayecto y calibre normales. Corazón de tamaño normal. Linfonodos mediastínicos de tamaño normal. Pequeños nódulos tiroídeos bilaterales. Hernias diafragmáticas posteriores bilaterales con contenido graso.
Impresión diagnóstica: Linfonodo mediastínico aumentado de tamaño, inespecífico. Pequeños nódulos tiroídeos.